Informe de TC de tórax
Descripción de hallazgos: Árbol traqueo-bronquial principal permeable. Traqueocele posterolateral derecho, sin signos de complicación. Engrosamiento bronquial bilateral con impactaciones mucosas. Dilataciones bronquiales y bronquiolares cilíndricas en segmentos basales del lóbulo inferior derecho y del lóbulo medio y algunas bronquiectasias quísticas en el segmento basal posterior del lóbulo inferior derecho, asociadas a múltiples micronodulos centrolobulillares periféricos bilaterales, con mayor compromiso de la región medio basales del pulmón derecho. Nódulos sólidos de hasta 7 mm en el segmento superior del lóbulo inferior derecho (imagen 161 y 171). Nódulo de 7 mm en segmento basal lateral del lóbulo inferior izquierdo (imagen 244) y otro de 4 mm (imagen 248). Dos opacidades nodulares sólidas alargadas, de morfología tubular en el segmento anterior del lóbulo superior derecho, la mayor de 14 mm (imágenes 128 y 123), posiblemente endobronquiales. No se observa focos de condensación. Leve enfisema centrolobulillar y paraseptal. No se observa derrame pleural ni pericárdico. Corazón de tamaño normal. Grandes vasos mediastínicos de calibre conservado. Ateromatosis aórtica, de vasos supraaórticos y coronarias. No se observan linfonodos mediastínicos mayores de 10 mm. Esqueleto torácico sin lesiones óseas destructivas. Cambios degenerativos dorsales.
Impresión: Bronquiectasias derechas y signos inflamatorios de la vía aérea. Enfisema pulmonar. Nódulos y opacidades nodulares sólidas bilaterales, de naturaleza indeterminada. Ateromatosis aórtica, de vasos supraaórticos y coronarias.